Hallazgos:
Vía aérea: sin alteraciones Pulmon: sin alteraciones, salvo algunas imágenes aisladas de enfisema centrolobulillar en ambos lobulos superiores. Aorta: discretamente dilatada, con algunas placas ateromatosas calcificadas. Tronco arterial braquiocefálico derecho tortuoso. Placa ateromatosa en arteria subclavia izquierda no significativa. No se observa dilatación de las arterias bronquiales. Arteria pulmonar: Dilatación de ambas ramas de la arteria pulmonar, miden aproximadamente 2,6 cm de diámetro. Las ramas arteriales intrapulmonares también se observan dilatadas, algunas con trayecto tortuoso “en tirabuzón”. No se observa defectos de llene sugerentes de trombo. Corazón: aumento de tamaño del ventrículo derecho. Relación VD/VI mayor de 1. No se observa trombo intracavitario. Calcificación aislada en arteria coronaria izquierda. No se observa derrame pericardico. Pequeña hernia hiatal.